TC de tórax

Descripción de hallazgos:
Tráquea y bronquios principales permeables. Esófago torácico presenta dilatación de contenido hidroaéreo en su tercio proximal y estenosis concéntrica por engrosamiento irregular por tejido de densidad de partes blandas en tercios medio y distal, en una extensión longitudinal de aproximadamente 60 mm. Grandes vasos mediastínicos de trayecto y calibre normal. Calcificación severa de la aorta torácica (prácticamente concéntrica en segmento ascendente). Calcificaciones coronarias. Severo enfisema panlobular que compromete todos los segmentos , con predominio apical donde se asocia a bulas confluentes de hasta 63 mm. Algunos elementos de patrón intersticial pulmonar difuso, caracterizado por bronquiectasias por tracción y reticulo intralobulillar periférico, de predominio basal. No se observa panalización. No se observan imágenes de condensación ni nódulos de aspecto sospechoso. No se observa derrame pleural. Adenopatías mediastínicas paraesofágicas, paratraqueales, ventana aortopulmonar, subcarinales e hilio pulmonar de hasta 15 mm en estos últimos a derecha. Corazón de tamaño normal. No se observa derrame pericardico. Esqueleto torácico sin lesiones traumáticas ni destructivas. Columna dorsal con cambios degenerativos.

Impresión diagnóstica:
Engrosamiento parietal irregular de esófago torácico en tercios medio y distal, de aspecto neoplásico. Adenopatías mediastínicas e hiliares. Severo enfisema pulmonar, escasa fibrosis cortical basal.